Descripción de hallazgos:
Vía aérea principal permeable. No se observan focos de condensación ni nódulos sospechosos. Persisten sin cambios nódulos calcificados en los segmentos apical del lóbulo superior derecho y basal lateral del lóbulo inferior izquierdo, benignos. Superficies pleurales y pericardio sin alteraciones. Grandes vasos mediastínicos permeables y de calibre normal. Ateromatosis cálcica aórtica. Corazón de tamaño normal. No se observan linfonodos mediastínicos aumentados de tamaño. Linfonodo cervical anterior izquierdo de 5 mm, sin cambios. Esqueleto torácico sin lesiones destructivas.

Impresión diagnóstica:
Examen sin evidencia de diseminación intratoráxica de primario conocido.